Descripción de hallazgos: Árbol traqueobronquial principal permeable. Cánula de traqueostomía, Extenso neumomediastino, con extensión hacia el cuello. Leve retracción del vidrio esmerilado bilateral hacia la periferia con aparición de patrón en empedrado y condensación en las zonas gravitatorio dependientes de los lobulos inferiores, en las que se observan bronquios levemente dilaltados. Enfisema centrolobulillar leve y paraseptal confluente, con una bula de 40 mm en el ápice del pulmón derecho, sin cambios. Se ha agregado leve derrame pleural bilateral, mayor a izquierda. Corazón de tamaño normal. Pericardio sin alteraciones. Grandes vasos mediastínicos de calibre normal. Escasa ateromatosis aórtica. Catéteres venosos centrales subclavio derecho y periférico izquierdo con extremo distal en la vena cava superior. No se observan linfonodos mediastínicos aumentados de tamaño. Esqueleto torácico sin lesiones de aspecto agresivo.
Impresión diagnóstica: Extenso neumomediastino. Neumonía multifocal con signos de organización (no necesariamente OP, pueden corresponder a signos de etapa fibroproliferativa de DAD). Derrame pleural bilateral leve. Enfisema pulmonar leve a moderado. Ateromatosis aórtica.